INFORME DE TC DE TÓRAX
DESCRIPCIÓN DE HALLAZGOS: Árbol traqueo-bronquial principal permeable. Pulmones sin imágenes de condensación. No se observa nódulos sospechosos. Dos nódulos sólidos de configuración poligonal, adyacente a la cisura mayor derecha, con aspecto de linfonodos intrapulmonares, sin cambios. Banda atelectásica basal derecha. Superficies pleurales y pericardio sin alteraciones. Corazón de tamaño normal. Calcificación del plano valvular aórtico. Grandes vasos mediastínicos de trayecto y calibre normales. Ateromatosis cálcica aórtica y de vasos supraaórticos. No se observa linfonodos mediastínicos aumentados de tamaño. No se visualiza lesiones óseas infiltrativas. Reservorio de quimioterapia en pared torácica derecha con extremo distal del catéter en aurícula derecha. Esófago dilatado, con contenido líquido y gas.
IMPRESIÓN: Estudio sin evidencias de diseminación intratorácica de primario conocido. Ateromatosis aórtica y de vasos supraaórticos.